Tomografía computada de tórax

Hallazgos:
Árbol traqueo-bronquial principal permeable. Pulmones adecuadamente insuflados. Extenso compromiso parenquimatoso del lóbulo superior izquierdo y en menor cuantía del lóbulo inferior ipsilateral, caracterizado por la presencia de numerosos focos de condensación, algunos cavitados, asociados a engrosamiento bronquial difuso y presencia de nódulos centrolobulillares que tienden a confluir y adoptar la configuración de árbol en brote. Superficies pleurales y pericardio sin alteraciones. Corazón de tamaño normal. Grandes vasos mediastínicos de trayecto y calibre normales. No se observan linfonodos mediastínicos aumentados de tamaño. Nódulo tiroideo derecho. Esqueleto torácico sin lesiones traumáticas ni infiltrativas evidentes.

Impresión:
Los hallazgos descritos en parenquima pulmonar son compatibles con un proceso inflamatorio-infeccioso en evolución. Considerar infección por TBC. Nódulo tiroideo derecho, que se sugiere estudiar con ultrasonido para mejor caracterización.